Descripción de hallazgos: Tubo de traqueostomía bien posicionado, sin cambios. Secreciones en vía aérea, especialmente proximal a la traqueostomía. Persisten cambios fibróticos extensos caracterizados por bronquiectasias y bronquielectasias por tracción, retículo periférico y áreas de panalización con similar distribución. Algunos focos de condensación periféricos bilaterales, que tampoco han variado. Enfisema pulmonar paraseptal, con algunos quistes de mayor tamaño en los ápices. Reducción del neumotórax izquierdo, actualmente laminar. No se observa derrame pleural. Extenso neumomediastino, que ha aumentado significativamente respecto a estudio previo, se extiende a las partes blandas de la región cervical baja y al espacio extrapleural bilateral. Leve enfisema de partes blandas en pared torácica anterior derecha. Corazón y grandes vasos mediastínicos sin variaciones. Sin derrame pericárdico. Ateromatosis aórtica. Catéter venoso central de inserción periférica derecho con extremo distal en vena cava superior. No han aparecido adenopatías. Linfonodo subcarinal calcificado. Esófago dilatado, con contenido líquido en su interior, impresiona de pared engrosada en forma difusa en este estudio no contrastado. Sonda enteral con extremo distal en esófago distal. No se observan lesiones óseas destructivas.
Impresión diagnóstica: Extenso neumomediastino. Neumotórax izquierdo laminar. Resolución del derrame pleural izquierdo. Ateromatosis aórtica. Dilatación y engrosamiento difuso del esófago, inespecífico. Resto del estudio sin cambios.